DESCRIPCIÓN DE HALLAZGOS:
Tráquea y bronquios permeables. Derrame pleural bilateral mayor a derecha, sin signos de tabicación. Atelectasia en los lóbulos inferiores, asociado al derrame, mayor a derecha. Grandes vasos del mediastino de trayecto normal Arteriosclerosis aórtica, de tronco supra aórticos y arterias coronarias. Leve dilatación focal en el cayado aórtico, con diámetro máximo de 2.8 cm a este nivel. Corazón de tamaño normal. Pericardio sin alteraciones. Linfonodos hiliares y mediastinicos de tamaño normal. Pequeño nódulo tiroideo izquierdo de 7 mm. No se observan lesiones óseas destructivas.

IMPRESIÓN:
Derrame pleural bilateral mayor a derecha. Atelectasia de los lóbulos inferiores, asociado al derrame. Aterosclerosis aórtica. Leve dilatación focal en el cayado aórtico.